TC de tórax
Descripción de hallazgos: Tráquea y bronquios principales permeables. La masa pulmonar central apical derecha mide aproximadamente 23 x 25 mm, sin variaciones significativas respecto a examen previo, Los numerosos nódulos y masas pulmonares bilaterales, con compromiso septal nodular, sin cambios significativos. Derrame pleural laminar a derecha y leve a izquierda. Sin cambios. Signos de pleurodesis basal izquierda. Grandes vasos mediastínicos de calibre y trayecto conservados. Corazón de tamaño normal. No se observa derrame pericárdico. Linfonodos mediastínicos de tamaño normal. Múltiples lesiones escleróticas y líticas óseas, con algunas lesiones expansivas en los arcos costales izquierdos, sin cambios significativos.
Impresión: Control de neoplasia pulmonar sin variaciones significativas respecto a estudio previo.